Hallazgos: Examen técnicamente limitado por artefactos de movimiento. Tubo endotraqueal en posición adecuada. Línea venosa en vena cava superior. Sonda transesofágica avanzada hasta abdomen. Foco de condensación en segmentos basales del lóbulo inferior izquierdo. Septos interlobulillares engrosados en ambos pulmones sugerentes de edema intersticial. Corazón discretamente de tamaño. No se observa derrame pericárdico. Escasas placas calcificadas en las paredes aórticas y en territorio de arterias coronarias. Calcificaciones en el plano valvular aórtico.